Informe de TC de tórax

Hallazgos:
Árbol traqueo-bronquial principal permeable. Han disminuido las opacidades en vidrio esmerilado peribroncovasculares del pulmón derecho descritas previamente. No se identifica focos de condensación ni nódulos sospechosos. Superficies pleurales y pericardio sin alteraciones. Corazón y grandes vasos mediastínicos sin alteraciones. Pequeña calcificación en arteria coronaria descendente anterior. Linfonodos mediastínicos de tamaño conservado. No se observa lesiones óseas traumáticas ni destructivas. Nódulo hipodenso tiroideo izquierdo de 14 mm. Catéter con reservorio en hemitórax superior derecho con extremo insinuado en aurícula derecha.

Impresión diagnóstica:
Sin evidencia de diseminación torácica de primario conocido. Disminución de las opacidades en vidrio esmerilado pulmonares derechas. Ateromatosis coronaria. Nódulo tiroideo izquierdo.